ANTECEDENTES CLÍNICOS:
Mola hidatiforme completa.

HALLAZGOS:
Vía aérea principal permeable. No se observa focos de condensación. Nódulos pulmonares sólidos de 4 mm en el lóbulo medio (imágenes 144 y 180). Nódulo calcificado en el lóbulo inferior derecho, benigno. Superficie pleural lisa, sin derrame. Grandes vasos mediastínicos de calibre normal. No se observa adenopatías. Corazón de tamaño normal. Tiroides heterogénea. Nódulos parcialmente calcificados en la mama izquierda. Prótesis mamarias bilaterales. No se observa lesiones óseas infiltrativas.

IMPRESIÓN:
Pequeños nódulos pulmonares del lóbulo medio, de naturaleza indeterminada.